Informe de TC de tórax
Hallazgos: Árbol traqueobronquial principal permeable. Leve dilatación bronquial basal. Opacidades pleuro pulmonares bilaterales en ambos ápices pulmonares, de aspecto secuelar Cambios postquirúrgicos de toracotomía izquierda, del segmento ápico posterior ipsilateral. Atelectasias subsegmentarias basales posteriores izquierdas Leve a moderado enfisema paraseptal y centrolobulillar con una bula de hasta 26 mm, a derecha (imagen 60) Tenues opacidades en vidrio esmerilado periféricas en los segmentos lingulares, asociado a bronquiolectasias que impresionan de aspecto secuelar No se observa imágenes de condensación Nódulo pulmonar sólido de 5 mm en el segmento lateral del lóbulo medio (imagen 226). Nódulo pulmonar subsolido, con componente mixto de 5 mm, el segmento lateral basal del lóbulo inferior derecho (imagen 279) Pequeños nódulos subpleurales en el segmento anterior del lóbulo inferior izquierdo, de hasta 3 mm Se identifican otros pequeños nódulos pulmonares (imagen 274, 310) Pequeño granuloma calcificado. No se observa derrame pleural. Corazón de tamaño normal. No se observa derrame pericárdico. Grandes vasos mediastínicos de trayecto y calibre conservados. Ateromatosis aorto-coronario No se observa linfonodos mediastínicos mayores a 10 mm. Esqueleto torácico sin lesiones traumáticas ni infiltrativas. Nódulo ovalado, con densidad de partes blandas, de 19 mm en eje mayor, el tejido celular subcutáneo del segmento cervical anterior medio, por delante del cartílago tiroides Clips quirúrgicos en el lecho vesicular
Impresión: Pequeños nódulos pulmonares bilaterales, de aspecto inespecífico. Leve a moderado enfisema pulmonar. Nódulo en el tejido celular subcutáneo cervical anterior. Ateromatosis aortocoronaria.